TC de tórax
Hallazgos: Árbol tráqueo-bronquial principal permeable. Grandes vasos mediastínicos de trayecto y calibre normales. Aorta con calcificaciones parietales. Catéter venoso con extremo distal en vena cava superior. Pulmones hipoinsuflados, sin imágenes de condensación. Nódulo de 3 mm en el segmento anterior del LSD, sin cambios. Nódulo subpleural de 6 mm en el segmento superior del LID, sin cambios. Nódulo periférico de 5 mm en el segmento basal posterior del LID, sin cambios. No se observa derrame pleural. No se observa linfonodos mediastínicos aumentados de tamaño. Corazón de tamaño normal.
Impresión diagnóstica: Nódulos pulmonares de naturaleza indeterminada, sin cambios respecto a examen previo.